TC de tórax

Antecedentes:
Nódulo pulmonar lóbulo inferior izquierdo.

Hallazgos:
Tráquea y bronquios principales permeables. Leve engrosamiento bronquial difuso. No se identifican imágenes de condensación ni nódulos mayores de 5 mm. Pequeño nódulo subpleural basal izquierdo (imagen 241) de 4 mm, inespecífico. Nódulo adosado a la cisura izquierda y de morfología triangular de 4 mm, que posiblemente corresponde a un linfonodo intrapulmonar. Pericardio sin alteraciones. No se observa derrame pleural. Grandes vasos mediastínicos de calibre y trayecto conservados. No se identifican linfonodos mediastínicos aumentados de tamaño. Esqueleto torácico sin lesiones infiltrativas ni destructivas evidentes. En segmentos visibles del abdomen se identifican lesiones hepáticas de hasta 17 mm y con densidad líquida que posiblemente corresponden a quistes.

Impresión:
Examen sin hallazgos patológicos significativos.